Hallazgos: Árbol traqueo-bronquial principal permeable. Leve engrosamiento bronquial difuso. Pulmones con opacidades parcheadas en vidrio esmerilado, bilaterales, de predominio periférico y en los lóbulos inferiores. Alguna de estas son de forma redondeada y que comprometen aproximadamente menos del 50% el parénquima pulmonar. Bandas atelectásicas en los lóbulos inferiores. No se identifican nódulos pulmonares mayores de 5 mm de diámetro. No se identifica derrame pleural. Pericardio sin alteraciones. Corazón de tamaño normal. Grandes vasos mediastínicos de trayecto y calibre normales. Tronco arteria pulmonar de 26 mm de diámetro. Linfonodos mediastínicos de tamaño normal. Esqueleto torácico sin lesiones.
Impresión: Neumonía multifocal con hallazgos altamente sugerente con neumopatía CoVID 19.